Tomografía computada de tórax

Hallazgos:
Vía aérea principal permeable, se ha retirado tubo traqueal. Han disminuido significativamente las opacidades de relleno alveolar en forma bilateral, predominando actualmente el vidrio esmerilado y algunas opacidades en banda. Han reexpandido casi completamente las atelectasias bibasales. No se observa nuevos focos de condensación. Ha disminuido el derrame pleural en forma bilateral, siendo leve a derecha y laminar a izquierda. Corazón de tamaño normal, con catéteres venosos centrales yugular derecho en aurícula derecha y subclavio izquierdo en vena cava superior. Tenues calcificaciones valvulares aórticas. Signos de trombosis venosa crónica yugular interna izquierda. Restantes vasos del mediastino de calibre normal, el tronco de la arteria pulmonar se encuentra dentro de límite máximo de la normalidad. Ateromatosis aórtica. No hay adenopatías mediastínicas. No se observa lesiones óseas destructivas. Sonda enteral avanzada a abdomen.

Impresión diagnóstica:
Significativa disminución de las opacidades alveolares bilaterales, del derrame pleural bilateral y reexpansión de las atelectasias bibasales. Resto del examen sin cambios significativos.